HALLAZGOS: Se logra adecuado contraste a nivel de arteria pulmonar y ramas segmentarias. No se observan defectos de llene sugerentes de trombos. Arteria pulmonar a nivel de la bifurcación de calibre normal. Cámaras cardiacas de tamaño normal, sin desviación de septo y con relación VD/VI menor a 1. Árbol tráqueo-bronquial principal permeable. Grandes vasos mediastínicos de trayecto y calibre normal. Pulmones bien insuflados, sin imágenes de condensación ni nódulos. Finas bandas atelectásicas basales bilaterales. No se observa derrame pleural. No se observa linfonodos mediastínicos aumentados de tamaño. Hígado disminuido de tamaño, con prominencia del lóbulo caudado, de bordes lobulados y parénquima heterogéneo. No se observan lesiones focales en sus segmentos visibles. Bazo aumentado de tamaño, mide hasta 15 cm, asociado a circulación colateral peri esplénica y adenopatías en hilio hepático y esplénico de hasta 11 mm. Liquido libre intrabdominal, de predominio peri hepático y peri esplénico.
IMPRESIÓN: Examen negativo para tromboembolismo pulmonar. Signos de daño hepático crónico con signos de hipertensión portal caracterizados por circulación colateral, esplenomegalia y ascitis.